TC de tórax
Descripción de hallazgos: Aorta torácica La válvula presenta morfología tricúspide, con extensa calcificación y engrosamiento de sus velos. El índice de calcio en de 2980 unidades Agatston (UA). Planimetría de 0.70 cm². La calcificación que se extiende hacia el tracto de salida del VI en 10 mm. Placas de ateroma calcificadas no obstructivas en la aorta ascendente, descendente y arco aórtico. La inclinación del aorta ascendente con respecto a la horizontal en de 47° Ateromatosis cálcica en vasos supra aórticos. Tronco aórticos abdominales permeables y de calibre conservado. Anillo - Diámetros: 24 x 19 mm - Área: 336 mm² - Perímetro: 67 mm Medidas (mm) Senos de Valsalva 28 x 27 x 26 mm Unión sino-tubular 25 mm Aorta ascendente 30 mm Cayado: 25 mm Aorta descendente 23 mm Suprarrenal: 19 mm Infrarrenal: 12 mm. Distancia tronco izquierdo -anillo : 11 mm Distancia c. derecha - anillo : 11 mm Arterias ilíacas diámetro mínimo (mm) Derecha Iliaca común : 8 Iliaca externa : 6.5 Femoral común : 6,8 Izquierda Iliaca común : 6.7 Iliaca externa : 6,7 Femoral común : 6,1 Arterias ilíacas diámetro calcificación: Derecha Iliaca común : moderado Iliaca externa : sin calcificación Femoral común : sin calcificación Izquierda Iliaca común : leve Iliaca externa : leve Femoral común : leve Arterias ilíacas tortuosidad: Derecha Iliaca común : leve Iliaca externa : leve Femoral común : leve Izquierda Iliaca común : leve Iliaca externa : leve Femoral común : leve Otros hallazgos: Corazón de tamaño normal. Calcificación en el anillo mitral. Aterosclerosis coronaria con placa parcialmente calcificada en la CD. Pequeños nódulos pulmonares no mayores de 5 mm. No se observan focos de condensación. Hígado aumentado de tamaño. Dilatación de vía biliar intra y extrahepática que se afina progresivamente de diámetro máximo de 14 mm a distal. Cambios postquirúrgicos de bypass gástrico. Divertículos de colon. Vejiga escasamente distendida. No se identifican lesiones óseas.
Impresión: Accesos vasculares iliofemorales de amplitud suficiente Aterosclerosis coronaria.